Hallazgos:
Árbol tráqueo-bronquial principal permeable. Grandes vasos mediastínicos de trayecto y calibre normal. Múltiples focos de condensación bilaterales subpleurales y peribroncovasculares asociados a nódulos centrolobulillares en árbol en brote en el segmento superior del lóbulo inferior derecho, que impresionan de etiología inflamatoria-infecciosa. No se observan imágenes de cavitación No se observa derrame pleural. Adenopatias subcarinales y paratraqueales derechas Corazón de tamaño normal.

Impresión diagnóstica:
Múltiples focos de condensación bilaterales posiblemente de etiología inflamatoria-infecciosa. Adenopatias mediastínicas.